Informe de TC de tórax
Hallazgos: Árbol tráqueo-bronquial principal permeable. Grandes vasos mediastínicos de trayecto y calibre normal. Ateromatosis aórtica y de arterias coronarias. Pulmones bien insuflados, con signos de enfermedad pulmonar intersticial caracterizada por opacidades lineales irregulares en la periferia, asociados a aumento de densidad en vidrio esmerilado, además de bronquiectasias por tracción en zonas inferiores, sin variaciones significativas. No se observan nódulos definidos. Granuloma calcificado en el pulmón izquierdo. No se observa derrame pleural. Linfonodos mediastínicos menores de 10 mm. Corazón de tamaño normal. Catéter de quimioterapia en zona pectoral izquierda con extremo en vena cava superior.
Impresión: Granuloma calcificado en segmento lingular Enfermedad pulmonar intersticial sin patrón de UIP